Informe de TC de tórax

Hallazgos:
Árbol tráqueo-bronquial principal permeable. Grandes vasos mediastínicos de trayecto y calibre normales. Pulmones sin imágenes de condensación ni nódulos mayores de 3 mm. No se observa derrame pleural. No se observa linfonodos mediastínicos aumentados de tamaño. Algunos linfonodos axilares bilaterales de hasta 10 mm. Corazón de tamaño normal. Catéter subclavio izquierdo con extremo distal situado en vena cava superior

Impresión diagnóstica:
Examen sin hallazgos de significado patológico.